Informe de TC de tórax

Descripción de hallazgos:
Aorta de trayecto y calibre habitual. No se observan signos de hematomas intramurales, disección ni ulceras perforantes. Finas placas de ateroma cálcico a nivel del cayado aórtico. Corazón de tamaño normal. No hay derrame pericardio. La arteria pulmonar presenta un diámetro de 30 mm. previo a su bifurcación. No se identifican defectos de llene sugerentes de trombos, ni tampoco de sus ramas segmentarias. No se observa neumotórax ni derrame pleural. Pequeño nódulo pulmonar en lóbulo medio de 4 mm. Como hallazgo incidental se observa quistes simples hepáticos de hasta 16 mm y renales bilaterales, de hasta 17 mm.

Impresión diagnóstica:
Examen negativo para síndrome aórtico agudo y tromboembolismo pulmonar. Pequeño nódulo pulmonar derecho de carácter inespecífico. Quistes simples renales y hepáticos.